TC de tórax
ANTECEDENTES CLINICOS: Disnea progresiva de 2 meses de evolución. Obs. tromboembolismo pulmonar. En territorio vascular pulmonar se observa disminución de calibre de arteria para el segmento anterior del lóbulo superior, segmento apical de este mismo lóbulo, obliteración de arteria para el lóbulo medio y disminución de calibre de arteria para el segmento anterior del lóbulo inferior. Hay un pequeño trombo marginal que cabalga sobre la bifurcación en el lóbulo inferior derecho entre el segmento medial y anterior. En el territorio vascular izquierdo se observa disminución de calibre del vaso para el segmento lingular. Dilatación de arterias bronquiales alrededor de la carina. Aumento de calibre del tronco en arteria pulmonar la que alcanza hasta 3,6 cm. Aumento de diámetro del ventrículo derecho con una relación ventrículo derecho- ventrículo izquierdo mayor de 1. Leve derrame pleural bilateral mayor a izquierda. En el segmento posterior del lóbulo superior derecho se observa un foco de condensación periférico que contacta levemente la superficie pleural, rodeado por un halo en vidrio esmerilado. En el segmento anterior del lóbulo superior izquierdo se observa otro foco de condensación de similares características, con broncograma aéreo. En ambas regiones hiliares se observa engrosamiento peribronquial que disminuye levemente el calibre del bronquio para el segmento medial del lóbulo medio y en parte también las porciones central del los bronquios para segmentos basales izquierdos. Linfonodos mediastínicos levemente aumentados de tamaño en la región subcarinal. Glándulas suprarrenales normales.
Impresión: Hallazgos compatibles con tromboembolismo pulmonar crónico. Los focos de condensación descritos posiblemente corresponden a infarto pulmonar. Signos de sobrecarga ventricular derecha e hipertensión pulmonar. Leve derrame pleural bilateral. Se recomienda controlar para observar evolución de las condensaciones y el engrosamiento bronquial descrito.